TC de tórax

Hallazgos:
Árbol tráqueo-bronquial principal permeable. Oclusion con material hipodenso de los bronquios lobares del LM y LID, con impactacion mucosa a distal. Corazón de tamaño normal. Grandes vasos mediastínicos de trayecto y calibre normal. Ateromatosis calcica en cayado y aorta descendente. Calcificaciones parietales en arterias coronarias. Leve enfisema paraseptal y centroacinar. Opacidad pericisural plana 7 mm y nódulo calcificado de 2 mm en el segmento lateral del lóbulo medio. Pequeña calcificacion subpleural de 4 mm en el segmento basal antero medial del LII. No se observa derrame pleural ni neumotórax. No se observa linfonodos mediastínicos aumentados de tamaño. No se identifican lesiones traumáticas en pared torácica.

Impresión diagnóstica:
Ocusion bronquial lobar de LM y LID, con fenomenos de impactacion mucosa distal. Leve enfisema pulmonar. Ateromatosis calcica aortica y arterias coronarias.